Hallazgos: Vía aérea principal permeable. No se observa focos de condensación. Nódulo de 6 mm en el segmento anterior del lóbulo superior derecho (imagen 129), adyacente a la cisura menor, sin cambios. No se observa derrame pleural ni neumotórax. Superficie pleural lisa. Grandes vasos mediastínicos permeables y de calibre normal. Corazón de tamaño normal, sin derrame pericárdico. No se identifica adenopatías mediastínicas, hiliares ni axilares. Esqueleto torácico sin lesiones de aspecto infiltrativo.
Impresión: Nódulo pulmonar del lóbulo superior derecho, que puede corresponder a linfonodo intrapulmonar, sin cambios.